Hallazgos:
Nódulo pulmonar de 2 mm de diámetro en el segmento lateral del lóbulo medio sin cambios con respecto a TAC previo. Pequeños nódulos pulmonares calcificados de aspecto benigno. No han aparecido nuevos nódulos pulmonares. Ha aparecido un derrame pleural a derecha de leve a moderada cuantía. El árbol traqueobronquial principal se observa permeable. Las estructuras vasculares mediastínicas no presentan alteraciones. No se observan linfonodos mediastínicos aumentados de tamaño. Cámaras cardiacas de tamaño normal.

Impresión diagnóstica:
Pequeño nódulo pulmonar de naturaleza indeterminada estable en tamaño. Derrame pleural derecho.